Informe de TC de tórax
Hallazgos: Vía aérea principal permeable. Nódulos sólidos de 4 mm en segmento anterior del lóbulo superior izquierdo (imagen 63) de 2 mm en el segmento anterior del lóbulo superior derecho (89) y en el segmento basal posterior derecho de 4 mm (imagen 151). En el lóbulo superior izquierdo se aprecian algunos nódulos calcificados en el centro, de hasta 7 mm, benignos. Tenues opacidades en vidrio esmerilado alargadas periféricas en el segmento ápico-posterior del LSI, inespecíficas. No se observa imágenes de condensación, derrame pleural ni pericárdico. Corazón de tamaño normal. Calcificaciones coronarias. Grandes vasos mediastínicos de calibre normal. Calcificaciones parietales aórticas y en troncos supraaórticos. No se observa linfonodos mediastínicos aumentados de tamaño. Esqueleto torácico sin lesiones infiltrativas. Pequeña hernia hiatal por deslizamiento. Nódulos tiroideos derechos calcificados.
Impresión: Pequeños nódulos pulmonares bilaterales de naturaleza indeterminada. Ateromatosis aortocoronaria. Pequeña hernia hiatal